INFORME DE TC DE TÓRAX
HALLAZGOS: Tráquea y bronquios principales permeables. En el presente control se observa aumento de la densidad de los focos parcheados de relleno alveolar subpleurales de los lóbulos superiores, ahora corresponden a focos de condensación. También se observa focos de relleno alveolar periféricos peribroncovasculares en los lóbulos inferiores. Menor extensión de las opacidades en vidrio esmerilado del lóbulo inferior derecho y del lóbulo medio. Actualmente en el lóbulo inferior izquierdo las condensaciones corresponden fundamentalmente a vidrio esmerilado, que se acompaña de algunas condensaciones peribroncovasculares y bronquiectasias y bronquioloectasias por tracción. Leve derrame pleural bilateral, algo mayor a izquierda. Linfoadenopatías cervicales inferiores izquierdas, paratraqueal superior derecha, subcarinales e hiliares derechas de hasta 13 mm. Grandes vasos mediastínicos de calibre y trayecto conservado. Corazón de tamaño normal. No se identifica derrame pericárdico. Existe leve disminución de la densidad ósea difusa, más evidente en la columna vertebral, sin identificar lesiones óseas traumáticas.
IMPRESIÓN: Condensaciones multifocales. El compromiso de los lóbulos inferiores pudiera ser de origen inflamatorio - infeccioso en evolución, las condensaciones periféricas de los lóbulos superiores pudieran corresponder a neumonía organizada. Adenopatías mediastínicas, cervicales inferiores izquierdas e hiliares derechas. Leve derrame pleural bilateral, algo mayor a izquierda.